INFORME DE TC DE TÓRAX

HALLAZGOS:
Aorta torácica permeable y de calibre conservado, sin imágenes parietales hiperdensas ni flap de disección. Oclusión de los orígenes de las arterias subclavias, las que reciben el flujo a través de sendos by-pass que van desde las arterias carótidas comunes hasta las arterias subclavias, se encuentran permeables. Algunas calcificaciones en la pared de las arterias subclavias distales a las endoprótesis. Orígenes del tronco celíaco, arteria mesentérica superior y arterias renales permeables. Placas de ateroma parcialmente calcificadas parietales aórticas. Corazón de tamaño conservado. Calcificaciones en arterias coronarias. No se observa derrame pericárdico. Aneurisma del septo interauricular de aproximadamente 17 x 13 mm. No se observa trombos intracavitarios. Tronco arterial pulmonar de calibre normal, sin trombos en sus ramas principales. No se observa adenopatías mediastínicas. Pequeño linfonodo hiliar derecho de 6 mm. No se observa derrame pleural. Vía aérea principal permeable. Pequeño traqueocele posterolateral derecho. Algunas bronquiectasias quísticas y cilíndricas en la língula, lóbulo medio y lóbulos inferiores. No se observa focos de condensación. Atelectasias subsegmentarias bibasales. Esqueleto torácico sin lesiones destructivas. Hernia diafragmática anterior con contenido adiposo. Pequeña hernia hiatal por deslizamiento. Signos de gastrectomía parcial. Algunos divertículos en los segmentos visibles del colon, sin signos de complicación.

IMPRESIÓN:
Sin evidencias de compromiso aórtico agudo. By pass carótido- subclavios bilaterales permeables. Bronquiectasias bilaterales. Ateromatosis aortocoronaria.